Tomografía computada de tórax

Hallazgos:
Examen técnicamente adecuado, con buena opacificación de la arteria pulmonar y sus ramas. No se observan defectos de llene compatibles con trombos. Tronco de la arteria pulmonar de calibre normal. Corazón aumentado de tamaño, con relación VD/VI < 1 y sin desviación del septo. Mínima cantidad de líquido pericárdico. Se observa reflujo del medio de contraste a venas supra hepáticas. Dilatación aneurismática de la aorta ascendente de 40 mm de diámetro. Resto de grandes vasos mediastínicos sin alteraciones. Árbol traqueo-bronquial principal permeable. Moderado a severo derrame pleural bilateral asociado a condensación atelectásica de segmentos basales. No se observan linfonodos mediastínicos aumentados de tamaño. Esqueleto torácico sin lesiones destructivas.

Impresión:
Examen negativo para tromboembolismo pulmonar. Moderado a severo derrame pleural bilateral asociado a condensación atelectásica de segmentos basales. Cardiomegalia. Signos de insuficiencia cardiaca. Dilatación aneurismática de la aorta ascendente. Mínimo derrame pericárdico.